TOMOGRAFÍA COMPUTADA DE TÓRAX
HALLAZGOS: Árbol traqueo bronquial principal permeable. Hay un par de bronquios discretamente dilatados, en el segmento basal posterior del lóbulo inferior derecho y en el segmento medial del lóbulo medio, sin engrosamiento de sus paredes ni signos de impactación mucosa. Nódulo no calcificado de 4 mm en el lóbulo medio. Banda atelectásica subsegmentaria en el lóbulo medio. Nódulo densamente calcificado de 5 mm en el segmento anterior del lóbulo superior derecho. No observo derrame pleural. No hay adenopatías mediastínicas. Aorta y arteria pulmonar de calibre normal, ateromatosis calcificada de la aorta a nivel del istmo. Corazón de tamaño normal, no hay alteraciones en el pericardio. Se observa un área de parénquima aumentada de densidad y con imágenes reticulares en relación a un grueso osteofito en el segmento basal medial del lóbulo inferior, con aspecto de fibrosis focalizada a este nivel.
IMPRESIÓN DIAGNÓSTICA: Discretas bronquiectasias del lóbulo inferior derecho y lóbulo medio. Atelectasia subsegmentaria del lóbulo medio. Nódulo pulmonar de aspecto indeterminado en lóbulo medio.